Hallazgos: Árbol tráqueo-bronquial principal permeable. No se observan imágenes de condensación ni nódulos sospechosos. Discreto retículo, pequeñas bronquiectasias y bronquiolectasias hacia el aspecto medial del lóbulo inferior derecho, adyacentes a cambios osteofíticos degenerativos de la columna dorsal media y baja. Superficies pleurales y pericardio sin alteraciones. No se observa derrame pleural. Corazón de tamaño normal. Grandes vasos mediastínicos de trayecto y calibre normales. Mínimas calcificaciones en el arco aórtico. No se identifican linfonodos mediastínicos ni hiliares aumentados de tamaño. Esqueleto torácico sin lesiones de carácter agresivo. Espondilosis dorsal con prominentes osteofitos. Cicatrices parenquimatosas, un quiste simple de 22 mm en el polo superior y un cálculo de 10 mm (574 uh) en grupo calicial inferior del riñón izquierdo.
Impresión: Examen sin evidencia de enfermedad pulmonar intersticial. Espondilosis dorsal con discretos elementos de fibrosis asociados a los cambios osteofíticos de la columna dorsal, hallazgo sin traducción patológica significativa. Nefrolitiasis y quiste simple renal izquierdo.